Tomografía computada de tórax
Hallazgos: Examen técnicamente adecuado, con buena opacificación de la arteria pulmonar y sus ramas. No se observan defectos de llene en el árbol arterial pulmonar compatibles con trombos. Tronco de la arteria pulmonar de 27 mm de diámetro. Cardiomegalia. Cámaras cardiacas con relación VD/VI < 1. Derrame pericárdico leve. Grandes vasos mediastínicos sin alteraciones. Adenopatías paratraqueales, hiliares y subaórtica de hasta 19 mm de diámetro menor. Enfisema paraseptal y centrolobulillar. Foco de condensación y atelectasia en la língula y otro foco de condensación basal lateral izquierdo. Bandas atelectásicas subsegmentarias en lóbulos inferiores. Signos de engrosamiento septal liso de predominio en lóbulos superiores. Derrame pleural laminar izquierdo. Esqueleto torácico sin lesiones traumáticas ni infiltrativas evidentes.
Impresión: Examen sin evidencia de TEP. Enfisema paraseptal y centrolobulillar. Foco de condensación y atelectasia en la língula y basal lateral izquierdo. Adenopatías mediastínicas e hiliares. Cardiomegalia. Derrame pericárdico leve. Derrame pleural laminar izquierdo.